Tomografía computada de tórax
Descripción de hallazgos: Árbol traqueo-bronquial principal permeable. tubo de traqueostomía bien posicionado. Han aparecido focos de condensación en lóbulo medio, no visibles en estudio previos. Atelectasias subsegmentarias en los lóbulos inferiores. Leve derrame pleural bilateral, de menor cuantía que en estudio previo. Leve derrame pericárdico. Corazón de tamaño normal. Grandes vasos mediastínicos de calibre y trayecto normal. Ateromatosis cálcica de la aorta Catéter venoso yugular derecho con extremo distal insinuado en aurícula derecha. No se observan linfonodos mediastínicos aumentados de tamaño. Esqueleto torácico sin lesiones traumáticas ni infiltrativas evidentes. Son más enteral con extremo distal visible hasta duodeno.
Impresión: Aparición de focos de condensación en lóbulo medio que pueden ser de origen inflamatorio infeccioso. Leve derrame pleural bilateral, de menor cuantía que en estudios previos. Leve derrame pericárdico. Ateromatosis cálcica aórtica.